TOMOGRAFÍA COMPUTADA DE TÓRAX

HALLAZGOS:
Artefacto de movimiento respiratorio en las bases. Tráquea y bronquios principales permeables. Escasas imágenes de impactación mucosa de la vía aérea distal en lóbulo superior izquierdo. Persisten sin cambios los focos de vidrio esmerilado basales bilaterales y las bandas pleuroparenquimatosas. No se observan nuevos focos de condensación. Trazas de enfisema centrolobulillar Leve disminución del derrame pleural izquierdo, actualmente laminar. No se observa derrame pleural derecho ni pericárdico. No se identifican linfonodos mediastínicos, hiliares ni axilares aumentados de tamaño. Resto sin cambios.

IMPRESIÓN:
Estabilidad de los focos de vidrio esmerilado bibasal. Disminución de la cuantía del derrame pleural izquierdo.